TC de tórax

Hallazgos:
Árbol traqueobronquial principal permeable. Enfisema de predominio paraseptal y centrolobulillar moderado, sin cambios respecto al estudio previo. Nódulos sólidos de 4 y 7 mm en el segmento anterior del LSD (imagen 94) y en la región subpleural del segmento apical del LSI, sin cambios respecto al estudio previo. Atelectasias subsegmentarias del LSI y LID, sin cambios. Superficies pleurales y pericárdicas sin alteraciones. No se observan linfonodos aumentados de tamaño. Grandes vasos mediastínicos de trayecto habitual. Ateromatosis marginal en el cayado aórtico y vasos supraaórticos. Corazón de tamaño normal. Tiroides aumentada de tamaño a expensas de nódulo tiroideo izquierdo Esqueleto sin lesiones destructivas. Se observa aumento de la atenuación en las esquinas de cuerpos vertebrales T8-T9 que puede estar en relación a espondilosis y osteocondrosis local.

Impresión diagnóstica:
Nódulos pulmonares estables respecto a estudio previo. Enfisema pulmonar moderado.